TOMOGRAFÍA COMPUTADA DE TÓRAX
DESCRIPCIÓN DE HALLAZGOS: Árbol traqueo-bronquial principal permeable. Pulmones adecuadamente insuflados. Múltiples nódulos distribuidos en patrón al azar, asociado a imágenes en árbol en brote de predominio en los segmentos apicales de los lóbulos superiores y segmento superiores de los lóbulos inferiores en forma bilateral, mayor a izquierda. Destaca un conglomerado de estos nódulos que determinan una condensación cavitada en el segmento apicoposterior del LSI de 4 cm. Superficies pleurales y pericardio sin alteraciones. Corazón de tamaño normal. Grandes vasos mediastínicos de trayecto y calibre normales. Adenopatías hiliares y paratraqueales bilaterales, la mayor en la región paratraqueal derecha de 12 mm. Cambios degenerativos en la columna dorsal.
IMPRESIÓN DIAGNÓSTICA: Enfemedad de la vía aérea bilateral, mayor a izquierda, asociado foco de condensación cavitada en el LSI. Dentro de los diagnósticos diferenciales considerar tuberculosis.